Informe de TC de tórax
Hallazgos: Examen técnicamente adecuado, con buena opacificación de la arteria pulmonar y sus ramas. No se observan defectos de llene en el árbol arterial pulmonar compatibles con trombos. Tronco de la arteria pulmonar de 24 mm de diámetro. Cámaras cardiacas de tamaño conservado, con relación VD/VI < 1. Grandes vasos mediastínicos sin alteraciones evidentes. Han disminuido de tamaño las adenopatías mediastínicas descritas en estudio previo, las cuales actualmente miden hasta 14 mm de diámetro menor. No se observa derrame pleural ni pericárdico. Vía aérea principal permeable. En este control, no se observan signos de edema pulmonar. Tampoco se identifican focos de condensación ni nódulos pulmonares mayores de 5 mm. Escasas atelectasias subsegmentarias bibasales. Esqueleto torácico sin lesiones de aspecto agresivo.
Impresión diagnóstica: Sin evidencia de tromboembolismo pulmonar. Disminución de tamaño de las adenopatías mediastínicas, con regresión total de los signos de edema pulmonar agudo presentes en estudio previo.